INFORME DE TC DE TÓRAX

DESCRIPCIÓN DE HALLAZGOS:
El examen muestra una voluminosa formación quística que ocupa gran parte del pulmón derecho, y que actualmente mide 14 x 13 x 15 cms, sin cambios significativos respecto a examen anterior. Esta masa quística presenta contenido líquido y paredes engrosadas, de aspecto trilaminar. Además, determina compresión de estructuras vecinas, representado por atelectasia del LM y estenosis de sus bronquios segmentarios, desviación del mediastino hacia contralateral y compresión de la vena cava superior y arterias-venas pulmonares derechas. Pequeñas imágenes quísticas en el segmento hepático VIII. Resto del árbol tráqueo-bronquial permeable. Resto de los vasos mediastínicos de trayecto y calibre normal. Corazón de tamaño normal. Pulmón izquierdos sin imágenes de condensación ni nódulos sospechosos. Engrosamiento de los septos interlobulillares en el LSD, posiblemente secundarios a compresión. Superficies pleural y pericárdica sin alteraciones. Aumento en número de linfonodos mediastínicos, todos menores a 10 mm. Esqueleto óseo sin lesiones destructivas.

IMPRESIÓN:
Voluminosa formación quística pulmonar derecha, con efecto de masa según lo descrito, y sin cambios significativos respecto a examen previo. Considerar un quiste hidatídico como primera posibilidad.